Antecedentes: Sospecha de neumonía.
Descripción de hallazgos: Vía aérea principal permeable. No se observa focos de condensación ni nódulos pulmonares de carácter sospechoso. Derrame pleural laminar derecho y leve a izquierda. Engrosamiento septal liso pulmonar bilateral. Grandes vasos mediastínicos permeables y de calibre normal. Placas de ateroma parietales aórticas no calcificadas. Corazón de tamaño normal. Calcificaciones en el anillo valvular mitral. No se observa derrame pericárdico. Pequeños nódulos hipodensos tiroideos. No se observa linfonodos mayores de 10 mm. Sin lesiones óseas de carácter agresivo.
Impresión: Signos de edema pulmonar. Derrame pleural bilateral leve. Ateromatosis aórtica.